Tomografía computada de tórax

Hallazgos:
Vía aérea principal permeable. No se observa focos de condensación ni nódulos pulmonares sospechosos. No se observa derrame pleural. Grandes vasos mediastínicos de calibre y trayecto conservados, con finas placas de ateroma calcificadas aórticas en la unión sino-tubular. Corazón de tamaño normal. Calcificaciones en arterias coronarias. Linfonodos mediastínicos de tamaño normal.

Impresión diagnóstica:
Ateromatosis cálcica aórtica y de arterias coronarias.